TC de tórax

Hallazgos:
Tráquea y bronquios principales permeables. Engrosamiento de las paredes bronquiales. Tráquea con morfología en vaina de sable. Aumento difuso no homogéneo de la densidad del parénquima en vidrio esmerilado. Opacidades reticulares intralobulillares asociadas a bronquiolectasias por tracción de predominio periférico en lóbulos superiores e inferiores sin una clara gradiente ápico basal. No se observa panalización. No se observan imágenes de condensación ni nódulos sospechosos. Leve enfisema centro-lobulillar de predominio en ambos lóbulos superiores. No se observa derrame pleural. Corazón de tamaño normal. Pericardio sin alteraciones. Grandes vasos mediastínicos de trayecto y calibre normal. Adenopatias no confluentes en ambos hilios , mediastino paratraqueal y subaortico, miden hasta 12 mm. Fractura antigua del arco posterior de la octavo costilla izquierda. No se observan lesiones óseas destructivas. Nodulo subcutaneo dorsal de 30 mm, probablemente un quiste epidermico.

Impresión:
Alteración pulmonar difusa con enfisema asociado a fibrosis cortical basal y neumonia descamativa, en el espectro de daño por tabaco. Adenopatías hiliares y mediastinicas. Fractura costal antigua.